TOMOGRAFÍA COMPUTADA DE TÓRAX
DESCRIPCIÓN DE HALLAZGOS: Árbol traqueo bronquial principal permeable. No se observan focos de condensación ni nódulos mayores de 3 mm. Corazón de tamaño normal. Grandes vasos mediastínicos de calibre y trayecto conservados. Pleura y pericardio sin alteraciones. Esqueleto torácico sin lesiones traumáticas ni destructivas.
IMPRESIÓN: Examen sin hallazgos de significado patológico.